Tomografía computada de tórax

Hallazgos:
Vía aérea principal permeable. Secreciones traqueales. No se observa focos de condensación ni nódulos pulmonares sospechosos. Atelectasias en lóbulos inferiores. Moderado enfisema pulmonar de predominio centrolobulillar. No se observa derrame pleural. Superficie pleural lisa. Grandes vasos mediastínicos permeables y de calibre conservado. Placas de ateroma de predominio hipodenso aórticas, con irregularidad de su superficie en la aorta descendente. Reservorio de quimioterapia región pectoral izquierda con extremo distal de catéter en vena cava superior. Corazón de tamaño normal. No se observa derrame pericárdico. Calcificaciones parietales en arterias coronarias. No se identifica adenopatías mediastínicas, hay algunos ganglios hiliares y mediastínicos calcificados. Esqueleto torácico sin lesiones destructivas. Secuelas de fracturas costales derechas.

Impresión:
Sin evidencias de diseminación secundaria. Moderado enfisema pulmonar. Ateromatosis aortocoronaria.